TC de tórax

Hallazgos:
Árbol tráqueo-bronquial principal permeable. Grandes vasos mediastínicos de trayecto y calibre normal. Nódulo 5 mm en segmento basal lateral de LII. Nódulo calcificado de 2 mm en segmento basal medial de LID . Nodulo de 2 mm en el segmento apicoposterior de LSI. Enfisema centrolobulillar de predominio en lóbulos superiores. No se observa linfonodos mediastínicos aumentados de tamaño. Corazón de tamaño normal. Reservorio de quimioterapia con extremo distal de catéter en vena cava superior. Cambios degenerativos en columna dorsal. Aorta elongada con placas cálcicas parietales marginales.

Impresión diagnóstica:
Nódulos pulmonares de naturaleza indeterminada. Nodulo pulmonar calcificado de aspecto benigno. Enfisema pulmonar